Informe de TC de tórax
Hallazgos: Árbol traqueo-bronquial principal permeable. Parénquima pulmonar sin imágenes de condensación. Nódulos pulmonares en los segmentos apical del LSD, de 3 y 2 mm. (imagen 37), basal lateral del LID de hasta 5 mm. (imágenes 100, 103 y 112), basal posterior del LID (imagen 89) y apicoposterior del LSI, de 3 mm. (imagen 47) Nódulo calcificado del segmento superior del LII, de 5 mm, benigno. Corazón de tamaño normal. No se observa derrame pericárdico. Grandes vasos mediastínicos de trayecto y calibre normales No se observan linfonodos mediastínicos aumentados de tamaño. Escasa cantidad de tejido tímica anterior. No se observa derrame pleural. Esqueleto torácico sin lesiones óseas destructivas. Lesión hepática hipodensa de 15 mm. en el segmento IV, de naturaleza posiblemente quística.
Impresión: Pequeños nódulos pulmonares bilaterales de aspecto indeterminado.